Tomografía computada de tórax
Descripción de hallazgos: Tráquea y bronquios principales permeables. Tronco de la arteria pulmonar de calibre normal. Aorta elongada y levemente dilatada, particularmente en su porción ascendente que alcanza 41 mm. Pequeñas calcificaciones a nivel del plano valvular aórtico. No se observan linfonodos mediastínicos aumentados de tamaño. Corazón de tamaño normal. Pericardio fino. Calcificaciones en territorio de arterias coronarias. No se observan nódulos pulmonares sospechosos. No se observa derrame pleural. Nódulo hipodenso con aspecto de quiste en lóbulo hepático derecho, de 33 mm de diámetro.
Impresión: Ateromatosis coronaria. Ectasía aórtica.